Tomografía computada de tórax

Descripción de hallazgos:
Árbol tráqueo-bronquial principal permeable. Grandes vasos mediastínicos de trayecto y calibre normal. Ateromatosis calcica aortica. Pulmones bien insuflados, sin imágenes de condensación. Se observa nódulo calcificado de 4 mm de diámetro en el lóbulo medio, sin cambios. Nódulo de 3,7 mm descrito en examen anterior sin variaciones. Nódulo de 3 mm en el segmento basal anterior del lóbulo inferior derecho, sin cambios. Nódulo de 3,2 mm descrito en el segmento basal lateral del lóbulo inferior derecho sin cambios. Nódulo de 3 mm en segmento lateral del lóbulo medio de igual tamaño. No se observa derrame pleural. No se observa linfonodos mediastínicos aumentados de tamaño. Corazón de tamaño normal.

Impresión diagnóstica:
Control de nódulos pulmonares sin cambios desde el año 1999. Ateromatosis calcica aórtica.